Informe de TC de tórax

Hallazgos:
Examen técnicamente adecuado, con opacificación óptima de la aorta. La aorta es de calibre normal en todo su trayecto, sin dilataciones focales en su trayecto. La aorta ascendente mide 31 mm y la aorta descendente mide 18 mm. No se observan flaps de disección en todo su trayecto ni imágenes sugerentes de hematomas intramurales. Árbol tráqueo-bronquial principal permeable. No se observan focos de condensación, derrame pleural ni neumotórax. Opacidades en vidrio esmerilado parcheado basal inespecífico que posiblemente están en relación con un compromiso intersticial relacionado al tabaco. Dos pequeños nódulos pulmonares sólidos menores de 3 mm en el LSD. El tronco de la arteria pulmonar mide 23 mm. No se observa linfonodos mediastínicos aumentados de tamaño. Cámaras cardiacas de tamaño normal, sin desviación de septo y con relación VD/VI menor a 1. No se observa derrame pericárdico. Esqueleto óseo torácico sin alteraciones significativas.

Impresión diagnóstica:
Examen sin evidencia de patología aórtica aguda. Pequeños nódulos pulmonares derechos, de carácter inespecífico. Vidrio esmerilado basal que puede estar en relación con el hábito tabáquico.